DESCRIPCIÓN DE HALLAZGOS:
Árbol tráqueo-bronquial principal permeable. Grandes vasos mediastínicos de trayecto y calibre normal. Pulmones bien insuflados, sin imágenes de condensación. Múltiples nódulos subpleurales menores a 1 cm, sin cambios. Nódulo de 6 mm en segmento medial de lóbulo medio, sin cambios. Nódulo de 5 mm en el lóbulo superior izquierdo sin variación. No se observa derrame pleural. No se observa linfonodos mediastínicos aumentados de tamaño. Corazón de tamaño normal.

IMPRESIÓN:
Nódulos pulmonares sin cambios respecto a examen previo.